HALLAZGOS:
Árbol traqueo-bronquial principal permeable. Mínimo enfisema pulmonar paraseptal, sin cambios. No se observa imágenes de condensación. El nódulo sólido descrito previamente en el segmento superior del lóbulo inferior derecho mide 2 mm (imagen 173) y en examen previo medía 3 mm. No se observa nódulos mayores a 4 mm. Superficies pleurales y pericardio sin alteraciones. Corazón de tamaño normal. Grandes vasos mediastínicos de trayecto y calibre normales. Ateromatosis cálcica de la aorta. No se observan linfonodos mediastínicos aumentados de tamaño. Catéter con reservorio en región supraclavicular izquierda, con extremo distal en vena cava superior. Imagen nodular ovalada bien delimitada, aparentemente con una fina cápsula, con densidad de tejido adiposo en relación a los músculos de la región escapular derecha, de 26 mm, posiblemente lipoma, sin cambios.

IMPRESIÓN DIAGNÓSTICA:
Pequeño nódulo pulmonar del lóbulo inferior derecho, de menor tamaño. Mínimo enfisema pulmonar. Ateromatosis aórtica.